Informe de TC de tórax
Hallazgos: Árbol tráqueo-bronquial principal permeable. Pulmones bien insuflados, sin imágenes de condensación ni nódulos. No se observa derrame pleural. No se observa linfonodos mediastínicos aumentados de tamaño. Corazón de tamaño normal. Grandes vasos mediastínicos de trayecto y calibre normal. Remanente timico anterior persistente. Reservorio de quimioterapia en pared torácica con catéter subclavio izquierdo con extremo distal en vena cava superior.
Impresión: Examen sin evidencia de extensión torácica de su patología de base.